Hallazgos: Árbol tráqueo-bronquial principal permeable. Pulmones bien insuflados, sin imágenes de condensación. Se observan dos micronódulos de 3 mm en língula y un micronódulo de 3 milímetros en segmento superior del lóbulo inferior derecho. Escasas bandas atelectásicas bibasales. Pericardio sin alteraciones. No se observa derrame pleural. Corazón de tamaño normal. Grandes vasos mediastínicos de trayecto y calibre normal. Ateromatosis aortocoronaria y del plano valvular aórtico. No se observa linfonodos mediastínicos aumentados de tamaño. Acuñamiento anterior del cuerpo vertebral de T7. Aplastamiento parcial del cuerpo vertebral de T11.
Impresión: Ateromatosis aortocoronaria y del plano valvular aórtico. Acuñamiento anterior del cuerpo vertebral de T7. Aplastamiento parcial del cuerpo vertebral de T11.